Descripción de hallazgos: Adecuada opacificación de la arteria pulmonar y sus ramas. No se observa defectos de llenado en el árbol arterial pulmonar. El tronco de la arteria pulmonar y mide 22 mm. Corazón de tamaño normal. La relación VD/VI es menor a 1. No se observa engrosamiento ni derrame pericárdico Grandes vasos mediastínicos detalle de calibre normales. Ateromatosis calcificada aórtica. Árbol tráqueo bronquial principal permeable. No se observan focos de condensación. Nódulo calcificado de 3 mm en segmento anterior del lóbulo inferior derecho. Otros dos nódulos calcificados, uno en cada base pulmonar, de hasta 3 mm. No se observan nódulos de aspecto sospechoso. No se observa engrosamiento ni derrame pleural. No se observan adenopatías hiliares ni mediastínicas. Esqueleto torácico sin evidencia de lesión ósea traumática ni destructiva. Hígado de forma y tamaño normales, con disminución difusa de su densidad.
Impresión: Examen sin evidencia de tromboembolismo pulmonar. Esteatosis hepática difusa. Ateromatosis calcificada aórtica.